INFORME DE TC DE TÓRAX

DESCRIPCIÓN DE HALLAZGOS:
Raíz aórtica y aorta torácica de calibre y trayecto conservados en todos sus segmentos, con diámetro máximo a nivel de la aorta ascendente de hasta 23 mm. No se observan imágenes sugerentes de disección, hematomas ni estenosis significativas. Troncos supraaórticos de configuración habitual, permeables, sin imágenes de disección. Vasos mamarios internos sin alteraciones. Tronco de la arteria pulmonar de 20 mm de diámetro. Corazón de tamaño normal. No se observan linfonodos mediastínicos aumentados de tamaño. Pequeño linfonodo epipericárdico de 4 mm, inespecífico. Superficies pleurales y pericardio sin alteraciones. Árbol traqueo-bronquial principal permeable. Pulmones adecuadamente insuflados, sin imágenes de condensación ni nódulos de carácter sospechoso. Signos de luxofractura esternal, con pequeños fragmentos óseos adyacentes de hasta 7 mm, reacción perióstica y signos de consolidación en evolución, sin desplazamientos significativos.

IMPRESIÓN:
Estudio vascular torácico sin alteraciones. Control de fractura esternal, con signos de consolidación en evolución.